TC de tórax
Hallazgos: Vía aérea principal permeable. Engrosamiento bronquial difuso. No se observa imágenes de condensación ni nódulos sospechosos. Bandas atelectásicas lingulares y en el lóbulo medio. Destaca mayor hipodensidad del parénquima pulmonar de forma difusa, con menor calibre de las estructuras vasculares en comparación con examen previo, en adquisición en espiración corresponde a atrapamiento aéreo. Superficies pleurales y pericardio sin alteraciones. Corazón de tamaño normal. Grandes vasos mediastínicos de trayecto y calibre normales. El tronco de la arteria pulmonar mide 21 mm. No se observan linfonodos mediastínicos aumentados de tamaño. Fracturas antiguas del aspecto anterolateral del 2º arco costal derecho y del 9º arco posterior ipsilateral. No se observa lesiones óseas destructivas. Nódulo mamario derecho de 7 mm. Disminución difusa de la densidad hepática compatible con esteatosis.
Impresión: Engrosamiento bronquial difuso y signos de bronquiolitis constrictiva difusa. Pequeño nódulo mamario derecho.